Tomografía computada de tórax

Descripción de hallazgos:
Examen técnicamente adecuado, con buena opacificación de la arteria pulmonar y sus ramas. No se observan defectos de llene en el árbol arterial pulmonar compatibles con trombos. Tronco de la arteria pulmonar de 34 mm de diámetro. Corazón globalmente aumentado de tamaño, con cámaras cardiacas de tamaño conservado, con relación VD/VI < 1. No se observa derrame pericárdico. Grandes vasos mediastínicos de trayecto normal. Placas de ateroma marginales en segmentos proximales de ambas arterias subclavias, tronco arterial braquiocefálico, arco aórtico, aorta descendente, y de ambas coronarias. Adenopatías paratraqueales derechas de hasta 14 mm en el eje corto y paraaórticas de 11 mm. Árbol traqueo-bronquial principal permeable. Pulmones poco insuflados, nódulo de 5 mm en segmento anterior del lóbulo inferior derecho y de 6 mm paracisural en cisura menor, subpleural en segmento inferior lingular y de 5 mm en segmento apicoposterior del lóbulo superior izquierdo. Imagen quística en segmento superior del lóbulo inferior derecho. Derrame pleural bilateral de leve cuantía, que determina atelectasia de los segmentos basales posteriores. Esqueleto torácico sin lesiones. Reflujo del contraste endovenoso a través de venas hepáticas hacia vena cava.

Impresión:
Examen negativo para TEP. Derrame pleural leve bilateral que determina atelectasias pasivas de segmentos basales. Nódulos pulmonares inespecíficos. Cardiomegalia. Dilatación de la arteria pulmonar. Adenopatías mediastínicas paratraqueales y paraaórticas. Ateromatosis aortocoronaria y supraaórtica.